Hallazgos: Árbol tráqueo bronquial principal permeable. Grandes vasos mediastínicos de trayecto y calibre normal. Pulmones bien insuflados. No se observa condensación. En ambos campos pulmonares se observan opacidades nodulares periféricas de bordes poco definidos, tres en el segmento ápico posterior del lóbulo superior izquierdo y tres en el segmento posterior del LSD, uno de ellos con cavitación central. Se observan bandas atelectásicas subsegmentarias bilaterales, probablemente de tipo hipoventilatoria en los segmentos basales posteriores. No se observa derrame pleural. No se observan linfonodos mediastínicos aumentados de tamaño.. El corazón es de tamaño normal. Catéter venoso central en aurícula derecha. En el parénquima hepático se observan imágenes nodulares de aspecto quístico, una con un nivel hidroaéreo que impresionan ser abscesos hepáticos. Clip quirúrgicos sobre el lecho vesicular.
Impresión: Los hallazgos descritos a nivel del parénquima pulmonar pueden estar en el contexto de embolia séptica. Abscesos hepáticos múltiples.